Informe de TC de tórax
Hallazgos: Árbol tráqueo-bronquial principal permeable. Pulmones bien insuflados, sin imágenes de condensación ni nódulos. No se observa derrame pleural. No se observa linfonodos mediastínicos aumentados de tamaño. Discreto aumento del tejido adiposo mediastínico (responsable de la alteración del contorno mediastinico visible en radiografía simple). Grandes vasos mediastínicos de trayecto y calibre normal. La aorta ascendente mide 27 mm, la descendente mide 23 mm y el tronco de la arteria pulmonar mide 22 mm. Corazón de tamaño normal.
Impresión diagnóstica: Examen sin hallazgos patológicos, salvo discreta lipomatosis mediastínica.